HALLAZGOS:
Se obtuvo adecuado contraste del territorio arterial pulmonar con la inyección de contraste endovenoso. Tronco de la arteria pulmonar mide 2,8 cm. Hay un pequeño defecto de llene en la rama basal lateral para el lóbulo inferior derecho, parcialmente oclusivo. No se observa otros defectos de llene. Relación de diámetro VD - VI menor a 1. Calcificaciones del plano valvular mitral. Aorta torácica con calcificaciones parietales, mantiene calibre normal. Voluminosa hernia hiatal. Elevación del hemidiafragma izquierdo. En parénquima pulmonar se reconoce leve enfisema de distribución centro lobulillar, predominio lóbulo superiores. No se reconoce áreas de condensación. En el lóbulo tiroideo derecho se ve un nódulo parcialmente calcificado.

IMPRESIÓN:
Pequeño tromboembolismo pulmonar sub oclusivo de rama segmentaria del LID. Ateromatosis aórtica. Hernia hiatal. Nódulo tiroideo parcialmente calcificado, se sugiere evaluación dirigida con ultra sonido.